TC de tórax

Hallazgos:
Examen técnicamente adecuado, con buena opacificación de la arteria pulmonar y sus ramas. No se observan defectos de llene el árbol arterial pulmonar compatible con trombos. El tronco de la arteria pulmonar mide 24 mm. Cámaras cardíacas de tamaño conservado, con relación VD/VI < 1. Grandes vasos mediastínicos sin alteraciones. Adenopatías paratraqueal superior derecha, prevasculares y subcarinal, esta última alcanza los 18 mm en su eje menor. Superficie pleural y pericardio sin alteraciones. Tráquea y bronquios principales permeables, con aparente impactación mucosa en el bronquio principal derecho de 2 mm. Leve engrosamiento bronquial bilateral. El segmento medial del lóbulo medio se observa una masa a sólida de 6 x 3,3 por 4,5 cm, de centro hipodenso, con signos de sangrado activo arterial dependiente de una rama pulmonar subsegmentaria. Múltiples nódulos subsólidos centrolobulillares en el lóbulo medio. No se observan otros nódulos mayores de 5 mm. Opacidad en vidrio esmerilado periférica, bibasal Enfisema centrolobulillar y paraseptal en ambos lóbulos superiores. Esqueleto torácico sin lesiones traumáticas infiltrativas evidentes.

Impresión diagnóstica:
Examen sin evidencias de tromboembolismo pulmonar. Masa pulmonar de aspecto neoplásico del lóbulo medio, con centro necrótico y pequeños focos compatibles sangrado activo arterial. Múltiples nódulos subsólidos centrolobulillares en el lóbulo medio, que puede reflejar hemorragia alveolar o diseminación broncógena del primario conocido. Adenopatías mediastínicas. Vidrio del lado bibasal, inespecífico. Enfisema pulmonar.